Informe de TC de tórax

Descripción de hallazgos:
Vía aérea principal permeable. Nódulo pulmonar para cisural de 6 mm de diámetro en el segmento anterior de lóbulo superior derecho (imagen 74), con aspecto de linfonodo intrapulmonar. Impactación mucosa de bronquio subsegmentario en el lóbulo inferior derecho (imagen 75). Grandes vasos mediastínicos de trayecto y calibre normal. No se observa linfonodos mediastínicos aumentada tamaño. Corazón de tamaño normal. Pericardio fino.

Impresión:
Sin evidencia de diseminación intratorácica de su enfermedad de base.